Tomografía computada de tórax
Hallazgos: En el territorio vascular pulmonar no se observan defectos de llene que sugieran tromboembolismo. El tronco de la arteria pulmonar es de calibre normal, mide 23 mm. Corazón de tamaño normal. La relación ventrículo derecho - ventrículo izquierdo es menor de 1. Leve derrame pericárdico . Aorta torácica de trayecto y calibre conservado. En el parénquima pulmonar se observan atelectasias y extensa condensación en ambos lóbulos inferiores, mayor a derecha, con broncograma mucoso en su espesor, sin evidencias de necrosis. Leve derrame pleural derecho. Endoprótesis esofágica sin cambios de posición. Persiste una pequeña colección aérea peri protésica en la región superior que ha disminuido al comparar con estudio previo. Linfonodos mediastinicos de tamaño normal. Linfonodos hiliares derechos aumentado de tamaño. No se observa lesiones óseas destructivas.
Impresión: Examen negativo para tromboembolismo pulmonar. Extensas condensaciones pulmonares de los lóbulos inferiores. Leve derrame pleural derecho. Endoprótesis esofágica sin cambios significativos.